Informe de TC de tórax

Hallazgos:
Árbol traqueo bronquial principal permeable. Pulmones sin imágenes de condensación. Nódulo calcificado de 11 mm de diámetro en el segmento posterior de lóbulo superior derecho (Imagen 115), sin cambios en comparación a estudio previo. No se observa derrame pleural. Pericardio fino. Grandes vasos mediastínicos son de trayecto normal. El tronco de arteria pulmonar mide 25 mm. Ateromatosis calcificada en arco aórtico y aorta descendente. No se observan linfonodos mediastínicos aumentados de tamaño. No se evidencian lesiones traumáticas ni infiltrativas en esqueleto torácico, espondilosis dorsal.

Impresión:
Nódulo pulmonar calcificado de aspecto benigno, sin cambios significativos en comparación a estudio previo.